INFORME DE TC DE TÓRAX
DESCRIPCIÓN DE HALLAZGOS: Árbol traqueo-bronquial principal permeable. No se observan focos de condensación ni nódulos mayores de 4 mm. Atelectasias subsegmentarias en regiones basales de lóbulos inferiores. Superficie pleural y pericardio sin alteraciones. Corazón de tamaño normal. Grandes vasos mediastínicos de calibre y trayecto conservado. No se observan linfonodos mediastínicos mayores a 10 mm. A nivel del cuerpo vertebral de T12 se observa una lesión osteolítica de 10 mm, de bordes escleróticos, lobulados y bien definidos y áreas hiperdensas en su interior, de aspecto no agresivo, compatible con hemangioma. No se observa lesiones óseas sustitutivas.
IMPRESIÓN DIAGNÓSTICA: Examen sin evidencias de diseminación del tumor primario conocido.